TC DE TÓRAX
DESCRIPCIÓN DE HALLAZGOS: Examen técnicamente adecuado, con buena opacificación de la arteria pulmonar y sus ramas. No se observan defectos de llene en el árbol arterial pulmonar que sugieran trombos. Tronco de la arteria pulmonar de 32 mm de diámetro. Corazón aumentado de tamaño a expensas principalmente de las aurículas, con relación VD/VI cercana a 1. Aorta de calibre normal, con extensas placas de ateroma parcialmente calcificadas, algunas de ellas de superficie irregular, que se extienden hacia los troncos supraaórticos. Ateromatosis coronaria. No se observa linfonodos mediastínicos aumentados de tamaño. Leve derrame pleural bilateral mayor a izquierda. Pericardio fino. Árbol traqueo-bronquial principal permeable. Bronquiectasias cilíndricas con contenido aéreo en el lóbulo superior derecho. Opacidades en vidrio esmerilado peribroncovasculares perihiliares y otras periféricas en ambos campos pulmonares, de predominio en el lóbulo inferior derecho y lóbulo superior izquierdo. Se asocian a engrosamiento septal liso bilateral y algunas imágenes nodulares de hasta 8 mm. Atelectasia segmentos basales posteriores izquierdos. Esqueleto torácico sin lesiones destructivas ni infiltrativas evidentes.
IMPRESIÓN: Examen sin evidencias de tromboembolismo pulmonar. Opacidades nodulares y en vidrio esmerilado peribroncovasculares perihiliares bilaterales que pueden tener un origen inflamatorio - infeccioso. Engrosamiento septal liso bilateral, que traduce cierto grado de congestión pulmonar. Bronquiectasias cilíndricas en lóbulo superior derecho. Derrame pleural bilateral mayor a izquierda, de leve cuantía. Aumento de calibre del tronco de la arteria pulmonar, sugerente de hipertensión pulmonar. Ateromatosis aortocoronaria y de troncos supraaórticos. Cardiomegalia.